Informe de TC de tórax

Hallazgos:
Árbol traqueobronquial principal permeable. Nódulo de 5 mm en lóbulo inferior izquierdo (imagen 209). Nódulo de 5 mm en el lóbulo medio (imagen 153). Los nódulos descritos no han variado y no observo nuevos nódulos. Mínimo enfisema caracterizado por escasas bulas aisladas, sin cambios. Superficies pleurales, pericardio sin alteraciones. No se demostró lesión ósea destructiva.

Impresión diagnóstica:
Control de nódulos pulmonares, que permanecen estables.